DESCRIPCIÓN DE HALLAZGOS:
Árbol traqueo-bronquial principal permeable. Pulmones adecuadamente insuflados. En el lóbulo medio se observa múltiples lesiones quísticas agrupadas, la mayor de ellas de 15 mm, de pared gruesa e irregular, con áreas adyacentes de atenuación en vidrio esmerilado. Pequeñas condensaciones subsegmentarias bibasales posteriores. Nódulos indeterminados de hasta 4 mm pulmonares bilaterales. Enfisema pulmonar bilateral centrolobulillar y paraseptal extenso. No se observa derrame pleural ni neumotórax. Corazón globalmente aumentado de tamaño. Pericardio sin alteraciones. Grandes vasos mediastínicos de trayecto y calibre normales. Ateromatosis aórtica y de vasos supraaórticos. No se observan linfonodos mediastínicos aumentados de tamaño. Cambios degenerativos de la columna dorsal. No se identifica lesiones óseas destructivas. En las porciones visibles del abdomen, destaca hígado disminuido de tamaño, de contornos algo nodulares y lesión de la crteza renal izquierda, que impresiona sólida.

IMPRESIÓN:
Pequeña lesion quística compleja (en racimo y tabicada) en el lóbulo medio de aspecto indeterminado. Pequeñas condensaciones subsegmentarias bibasales posteriores. Pequeños nódulos pulmonares bilaterales, indeterminados. Enfisema pulmonar bilateral extenso. Ateromatosis aórtica y de vasos supra aórticos.